TC DE TÓRAX
ANTECEDENTES: Neumonía. Obs neumoconiosis.
HALLAZGOS: Tráquea y bronquios principales permeables. Leve engrosamiento bronquial. Algunas imágenes de impactación mucosa de bronquios distales de língula, lóbulo medio y en lóbulos inferiores. Opacidades de relleno alveolar y en vidrio esmerilado de distribución peribroncovascular bilaterales en todos los lóbulos, con mayor compromiso de los segmentos basales de lóbulos inferiores y lóbulo medio. Algunos nódulos centrolobulillares en lóbulos superiores, língula y lóbulo medio. Nódulo subpleural en lóbulo superior izquierdo de 10 mm (imagen 125). Otros pequeños nódulos bilaterales, el mayor de 7 mm en el segmento basal posterior del lóbulo inferior derecho. Grandes vasos mediastínicos de calibre y trayecto conservados. Placas ateromatosas calcificadas en arco de la aorta y porción descendente. Corazón de tamaño normal. Calcificaciones en el plano de la válvula aórtica y en el anillo mitral. Pericardio sin alteraciones. No se observa derrame pleural. No se observa adenopatías mediastínicas. Esqueleto torácico sin lesiones de aspecto agresivo. Fracturas costales bilaterales, con signos avanzados de consolidación. Leve disminución de altura de cuerpos vertebrales dorsales inferiores. Pequeñas imágenes escleróticas en arcos costales, inespecíficas. Pequeña hernia hiatal por deslizamiento.
IMPRESIÓN DIAGNÓSTICA: Focos de relleno alveolar bilaterales, de aspecto inflamatorio - infeccioso. Nódulos pulmonares bilaterales, el de mayor tamaño en el lóbulo superior derecho, de naturaleza indeterminada. Ateromatosis aórtica. Hernia hiatal.